Informe de TC de tórax

Hallazgos:
Enfisema de las partes blandas de la pared torácica en la región anterior y lateral derecha, el que se extiende hacia el espacio extrapleural del hemitórax derecho, y diseca planos mediastínicos periesofágico y periaórtico. Arbol traqueobronquial principal permeable. El parénquima pulmonar bien expandido, sin evidencias de focos de condensación, tenues opacidades reticulares intralobulillares de distribución periférica, no se observa panalización. No observo derrame pleural. Aorta y arteria pulmonar de calibre normal. Corazón de tamaño normal. No observo alteraciones pericárdicas.

Impresión diagnóstica:
Enfisema subcutáneo de pared torácica extendido hacia el espacio extrapleural del hemitórax derecho y mediastino. Finas opacidades intersticiales de aspecto inespecífico en ambos campos pulmonares. Atelectasia pasiva bibasal.